TC de tórax

Hallazgos:
Árbol traqueobronquial principal permeable. Parénquima pulmonar sin imágenes de condensación. Nódulos sólidos de 2 mm en el segmento apical del LSD (Imagen 65, 90) Nódulo sólido de 3 mm en el segmento apicoposterior del LSI (Imagen 153). Superficies pleurales y pericardio sin alteraciones. Corazón de tamaño normal. Grandes vasos mediastínicos de trayecto y calibre normales. Adenopatías mediastínicas e hiliares derechas de aspecto neoplásico. En el mediastino ocupan la regiones paratraqueales, subcarinal y superiores, con tendencia a formar un conglomerado de mayor tamaño en la región paratraqueal derecha, donde mide 26 mm en el eje menor. Adyacente a la vena cava se observa una adenopatía de 16 mm que disminuye levemente el calibre vascular a este nivel. Las adenopatías hiliares derechas son de menor tamaño, la mayor de ellas de 16 mm. Las adenopatías mediastínicas superiores se relacionan con adenopatías en las regiones cervicales inferiores, de mayor tamaño a izquierda, de hasta 28 mm en el eje menor. No se observan adenopatías a axilares o de las cadenas mamarias. También se observan ganglios aumentados de tamaño de la región retrocrural de hasta 13 mm en el eje menor. No se aprecia lesiones óseas traumáticas ni destructivas.

Impresión diagnóstica:
Múltiples adenopatías mediastínicas, hiliares derechas, cervicales inferiores y retrocrurales. Nódulos pulmonares inespecíficos.